Hallazgos: Árbol tráqueo-bronquial principal permeable. Condensaciones atelectásicas de segmentos basales en forma bilateral. No se observan nódulos sospechosos. Derrame pleural leve a derecha y laminar a izquierda.No se observa neumotórax. No se observa linfonodos mediastínicos aumentados de tamaño. Grandes vasos mediastínicos de trayecto y calibre normal. Placas calcificadas aorto coronarias, en plano valvular aórtico y grandes vasos supra aorticos. Corazón de tamaño normal. Pericardio sin alteraciones. Se observa una fractura de rasgo oblicuo en el tercio proximal del cuerpo del esternón, sin desplazamiento significativo. Riñones disminuidos de tamaño, con adelgazamiento difuso del grosor cortical, con algunos quistes de hasta 26 mm a derecha.Lesión nodular pancreática de aspecto quístico, de aproximadamente 28mm.
Impresión: Fractura del cuerpo esternal sin desplazamiento significativo. Condensaciones atelectásicas bibasales. Leve derrame pleural bilateral Ateromatosis calcica aortocoronaria y de grandes vasos supra aorticos. Signos de nefropatía crónica.Quistes renales. Lesión nodular pancreática de aspecto quístico.